Informe de TC de tórax

Hallazgos:
Árbol traqueo-bronquial principal permeable. Pulmones adecuadamente insuflados. Persisten las opacidades lineales irregulares y las áreas de vidrio esmerilado de predominio basal y periférico, sin cambios significativos respecto a examen previo. Superficies pleurales y pericardio sin alteraciones. Corazón y grandes vasos mediastínicos sin variaciones. Leve dilatación de la aorta ascendente, mide 42 mm. Ateromatosis cálcica aorto-coronaria. No se observan linfonodos mediastínicos aumentados de tamaño. Esqueleto torácico sin lesiones traumáticas ni infiltrativas evidentes. Nódulo tiroídeo derecho parcialmente calcificado, sin cambios. Incidentalmente, se identifica hernia hiatal por deslizamiento y quistes hepáticos.

Impresión diagnóstica:
Enfermedad pulmonar difusa secundaria a colagenopatía, sin cambios respecto a examen previo. Resto del examen sin cambios significativos.